TOMOGRAFÍA COMPUTADA DE TÓRAX

HALLAZGOS:
Árbol traqueo bronquial principal permeable. Algunos focos de impactación mucosa en los segmentos basales posteriores, de ambos lóbulos inferiores. Atelectasias subsegmentarias de ambos lóbulos inferiores. Focos de condensación y vidrio esmerilado multifocales, el mayor de ellos en el segmento apical y posterior el lóbulo superior derecho y otros más pequeños en el lóbulo medio, língula, segmento ápico posterior del lóbulo superior izquierdo y segmento basal posterior izquierdo, asociado a nódulos centrolobulillares e imágenes de árbol en brote tanto en lóbulo medio como língula. Superficies pleurales y pericárdicas sin alteraciones. Corazón de tamaño normal. Grandes vasos mediastínicos de trayecto y calibre normales. Extensa ateromatosis cálcica coronaria. Aumento de número de linfonodos mediastínicos paratraqueales inferiores y asociado a algunas adenopatías subcarinales de hasta 10 mm. Cambios degenerativos de columna dorsal.

IMPRESIÓN:
Focos de condensación multifocales asociados a imágenes de árbol en brote, sugerente de patología inflamatorio - infecciosa. Adenopatías mediastínicas. Ateromatosis cálcica coronaria.